Tomografía computada de tórax
Descripción de hallazgos: Examen con falta de opacificación de las ramas subsegmentarias de la arteria pulmonar. No se observan defectos de llene en el árbol arterial pulmonar compatibles con trombos. Tronco de la arteria pulmonar de 22 mm de diámetro. Cámaras cardiacas de tamaño conservado, con relación VD/VI < 1. Grandes vasos mediastínicos sin alteraciones. Pequeña placa parietal calcificada en arco aórtico. Adenopatía subcarinal de hasta 12 mm. Superficies pleurales y pericardio sin alteraciones. Árbol traqueo-bronquial principal permeable. Extensos focos en vidrio esmerilado de predominio periférico presentes en todos los lóbulos pulmonares. Focos de condensación periféricos panlobares de mayor tamaño en lóbulos inferiores. Esqueleto torácico sin lesiones destructivas evidentes. Cambios de aspecto degenerativo en columna dorsal. Pequeña hernia hiatal por desplazamiento. Incidentalmente se identifica disminución de densidad difusa del parénquima hepático, sugerente de esteatosis
Impresión: Examen sin evidencias de tromboembolismo pulmonar. Hallazgos descritos son altamente sugerentes de neumonía por COVID-19. Adenopatía subcarinal. Pequeña hernia hiatal. Esteatosis hepática difusa.